Descripción de hallazgos: Tráquea y bronquios principales permeables. Pequeño divertículo traqueal en su aspecto posterolateral derecho. Bronquiectasias cilíndricas en lóbulo medio y, en menor medida, en lóbulos inferiores. Grandes vasos mediastínicos de trayecto y calibre normal. Mínimas placas ateromatosas calcificadas en la aorta. Dilatación de arterias bronquiales desde la aorta descendente proximal, hasta 3 mm Nódulos sólidos de 5 mm en relación a la superficie pleural en el segmento lateral del lóbulo medio (imagen 189) y segmento basal posterior del LID, pueden corresponder a linfonodos intrapulmonares. No se observa nódulos de aspecto sospechoso. No se observa imágenes sugerentes de condensación. Superficies pleurales sin alteraciones. No se observa derrame pleural. No hay linfonodos mediastínicos aumentados de tamaño. Corazón de tamaño normal. No se aprecia derrame pericárdico. Esqueleto torácico sin lesiones destructivas ni traumáticas.
Impresión: Bronquiectasias bilaterales. Dilatación de arterias bronquiales. Ateromatosis cálcica aortica.